Informe de TC de tórax

Descripción de hallazgos:
Árbol traqueo-bronquial principal permeable. Pulmones adecuadamente insuflados, sin imágenes de condensación. Nódulo pulmonar sólido de 4 mm, ubicado en el segmento apical del lóbulo superior derecho (serie 6, imagen 36), sin variaciones respecto a estudios previos. Nódulo poligonal adyacente a la cisura mayor derecha, de 4 mm, sin cambios (serie 6, imagen 133). Nódulo calcificado en el segmento basal posterior del lóbulo inferior derecho, de 2 mm, sin variaciones. Adherencias cicatriciales en ambos ápices pulmonares. Finas bandas atelectásicas del lóbulo medio, língula y basal izquierda. Superficies pleurales y pericardio sin alteraciones. Corazón de tamaño normal. Grandes vasos mediastínicos de trayecto y calibre normales. No se observan linfonodos mediastínicos aumentados de tamaño. No se observan lesiones óseas traumáticas ni infiltrativas evidentes.

Impresión:
Nódulos pulmonares, sin cambios.